TC de tórax
Descripción de hallazgos: Árbol tráqueo-bronquial principal permeable. Nódulo paracisural de 2,5 mm en el lóbulo superior izquierdo, sin cambios Enfisema paraseptal apical bilateral. No se observa derrame pleural. No se observa linfonodos mediastínicos aumentados de tamaño. Grandes vasos mediastínicos de trayecto y calibre normal. Catéter de QMT con extremo distal en vena braquiocefálica. Corazón de tamaño normal.
Impresión: Pequeño nodulo pulmonar indeterminado, estable en tamaño